Informe de TC de tórax

Hallazgos:
Árbol traqueo-bronquial principal permeable. No se observan condensaciones pulmonares. Dos nódulos pulmonares sólidos uno sub-pleural de 5 mm en el lóbulo medio (imagen 139) y otro de 7 mm en el segmento basal-lateral del lóbulo inferior izquierdo (imagen 200). Atelectasias subsegmentarias del segmento medial del lóbulo medio y lineales basales izquierdas. Pleura y pericardio sin alteraciones. Corazón de tamaño normal. Grandes vasos mediastínicos de trayecto y calibre normales. Linfonodos mediastínicos menores de 10 mm de diámetro. Esqueleto torácico sin lesiones traumáticas ni destructivas evidentes. HALLAZGOS. Nódulos pulmonares sólidos en lóbulo medio y en el lóbulo inferior izquierdo, indeterminados. Se recomienda controlar entre 6-12 meses.